TC de tórax

Descripción de hallazgos:
Árbol traqueo-bronquial principal permeable. Pulmones sin imágenes de condensación. Pequeño nódulo pulmonar sólido de 3 mm y en el lóbulo medio (imagen 160), sin cambios. No han aparecido otros nódulos. Mínimo enfisema centrolobulillar, sin cambios. Superficies pleurales y pericardio sin alteraciones. Corazón de tamaño normal. Grandes vasos mediastínicos de trayecto y calibre normales. Algunas placas hipodensas en la aorta descendente. No se observa linfonodos mediastínicos aumentados de tamaño. Esqueleto torácico sin lesiones destructivas ni infiltrativas evidentes. Reservorio de quimioterapia pectoral derecho, con catéter con extremo distal en vena cava superior.

Impresión:
Pequeño nódulo pulmonar en lóbulo medio, sin variaciones. Resto sin cambios significativos.